HALLAZGOS:
Vía aérea principal permeable. Pequeño traqueocele derecho. No se observa imágenes de condensación. Nódulo de 4 mm en el LII (imagen 253). Nódulos centrolobulillares tenues en vidrio esmerilado bilaterales, de predominio en lóbulos superiores. Tenues opacidades reticulares de esmerilado periférica en lóbulos superiores y lóbulo medio. Enfisema centrolobulillar y paraseptal de predominio en lóbulos superiores. Corazón de tamaño normal. Calcificaciones coronarias. Grandes vasos mediastínicos de calibre y trayecto conservado. Ateromatosis de la aorta abdominal. No se observa linfonodos mediastínicos aumentados de tamaño. Esqueleto torácico sin lesiones traumáticas ni infiltrativas. Vesícula biliar con cálculo parcialmente calcificado en su interior. Bocio, nódulos tiroideos hipodensos a izquierda.

IMPRESIÓN:
Signos de bronquiolitis respiratoria asociada a alteración intersticial de limitada extensión. Mínimo enfisema. Nódulo pulmonar izquierdo de naturaleza indeterminada. Ateromatosis aórtica y coronaria. Bocio y nódulos tiroideos izquierdos. Colelitiasis.